Hallazgos:
Examen limitado en su interpretación por artefactos de movimiento y insuficiente opacificación distal. No se observan defectos de llene en el árbol arterial pulmonar proximal. A distal no es evaluable, especialmente en los lóbulos inferiores. Tronco de la arteria pulmonar de 20 mm de diámetro. Cámaras cardiacas de tamaño conservado, con relación VD/VI < 1. Grandes vasos mediastínicos sin alteraciones. No se observan linfonodos mediastínicos aumentados de tamaño. Superficies pleurales y pericardio sin alteraciones. Árbol traqueo-bronquial principal permeable. Tubo endotraqueal con extremo a 26 mm de la carina. Atelectasia completa de los segmentos basales del lóbulo inferior derecho, del segmento posterior del lóbulo superior derecho y del segmento basal posterior izquierdo. Leve derrame pleural izquierdo y leve a moderado a derecha. No se observan nódulos sospechosos. Esqueleto torácico sin lesiones de aspecto agresivo.

Impresión diagnóstica:
Examen sin evidentes imágenes de tromboembolismo pulmonar. No hay signos de sobrecarga ventricular derecha. Derrame pleural bilateral Atelectasia de los segmentos basales derechos y basal posterior izquierdo.